Descripción de hallazgos:
Tráquea y bronquios principales permeables. Extenso vidrio esmerilado pulmonar bilateral de predominio perihiliar, mayor en las regiones medias de los campos pulmonares. Se acompaña de pequeños nódulos en las bases y focos de condensación grandes en el segmento medial del lóbulo medio y en los segmentos basales posterior y lateral del lóbulo inferior izquierdo, la condensación del lóbulo medio se encuentra cavitada. Otros pequeños focos de relleno alveolar en segmento basal posterior del lóbulo inferior derecho. Leve enfisema pulmonar paraseptal. No se observa derrame pleural. Grandes vasos mediastínicos permeables y de calibre normal. Corazón de tamaño normal, no se observa derrame pericárdico. Adenopatías mediastínicas paratraqueales superiores e inferiores derechas, subaórticas, subcarinales e hiliares bilaterales de hasta 14 mm. Esófago distendido, con engrosamiento e hipercaptación difusa de la pared. Sin lesiones óseas de carácter agresivo.

Impresión diagnóstica:
Extenso vidrio esmerilado, micronódulos y condensaciones bilaterales, una de ellas cavitada, de aspecto inflamatorio - infeccioso. Considerar germen oportunista. Adenopatías hiliares y mediastínicas. Leve enfisema pulmonar.